Tomografía computada de tórax

Descripción de hallazgos:
Vía aérea principal permeable. Nódulo pericisural derecho de 2 mm (img. 46). Pequeños nódulos pulmonares izquierdos de hasta 4 mm, sin cambios. No se observan condensaciones. Atelectasia parcial del segmento medial del lóbulo medio. No se observa derrame pleural. Corazón de tamaño normal. Grandes vasos mediastínicos de trayecto y calibre normal. El tronco de la arteria pulmonar mide 24 mm y la aorta ascendente mide 29 mm. No se observan linfonodos mediastínicos de más de 10 mm de diámetro. Esqueleto torácico sin lesiones destructivas.

Impresión diagnóstica:
Pequeños nódulos pulmonares estables en tamaño.